DESCRIPCIÓN DE HALLAZGOS: Árbol tráqueo-bronquial principal permeable. Pulmones bien insuflados, sin imágenes de condensación. Persisten nódulos pulmonares espiculados sin cambios desde el año 2011. Disminución de las opacidades en vidrio esmerilado localizadas a nivel paravertebral basal derecho y en la língula. Superficies pleurales y pericardio sin alteraciones. Corazón y grandes vasos sin cambios. No se observan linfonodos mediastínicos aumentados de tamaño.. Catéter venoso central subclavio izquierdo con su extremo en vena cava superior. Persiste lesión mural sólida de 18 mm en el tercio medio del esófago, que impronta el lumen, estable respecto a examen previo. Hemangioma vertebral en el cuerpo vertebral de T12, sin variaciones respecto a examen previo. Mastectomía radical derecha.
IMPRESIÓN: Nódulos pulmonares estables. Lesión mural sólida esofágica, estable respecto a examen previo.